Hallazgos:
Tráquea y bronquios principales permeables. No se observa focos de condensación pulmonar. Opacidades nodulares en vidrio esmerilado en segmentos apical, anterior y posterior del lóbulo superior derecho y en el apicoposterior del lóbulo superior izquierdo, el mayor de 9 mm (imagen 79). Nódulo sólido en el segmento anterior del lóbulo superior derecho, mide 5 mm (imagen 84), con calcificación central, benigno y otro sólido de 6 mm en el segmento basal lateral del lóbulo inferior derecho (imagen 199). Atelectasia del segmento superior del lóbulo inferior derecho con bronquiectasias y pequeños nódulos calcificados. Pleura y pericardio sin alteraciones. Corazón de tamaño normal. Grandes vasos mediastínicos de trayecto calibre normales. Ateromatosis aórtica y de vasos supraaórticos. No se observa linfonodos mediastínicos o hiliares mayores de 10 mm. Linfonodos paratraqueal inferior derecho e hiliares derechos calcificados. Esqueleto torácico sin lesiones óseas traumáticas ni de aspecto agresivo. Pequeña hernia hiatal por deslizamiento. Dilatación de la vía biliar intrahepática izquierda y extrahepática, de hasta 14 mm en el colédoco.

Impresión diagnóstica:
Opacidades nodulares bilaterales en vidrio esmerilado, de naturaleza indeterminada, pudieran ser de origen inflamatorio. Se sugiere controlar en tres a seis meses. Pequeño nódulo pulmonar sólido en el lóbulo inferior derecho, de naturaleza indeterminada. Atelectasia crónica del segmento superior del lóbulo inferior derecho. Ateromatosis aortocoronaria. Dilatación de la vía biliar intra y extrahepática.